INFORME DE TC DE TÓRAX
DESCRIPCIÓN DE HALLAZGOS: Tráquea y bronquios permeables, de calibre conservado. Signos de enfermedad pulmonar intersticial fibrosa caracterizado por opacidades lineales e interfases irregulares de predomino cortical periférico, asociado a bronquiectasias y bronquiolectasias por tracción. Aumento atenuación en vidrio esmerilado en las mismas zonas de reticulado. No se observan focos de condensación, nódulos ni signos de atrapamiento aéreo. Superficies pleurales normales. Grandes vasos del mediastino de trayecto y calibre normal. Placas de calcio en la pared aórtica. Corazón de tamaño normal. No se observan linfonodos hiliares o mediastínicos aumentado de tamaño. Linfonodos calcificados en el mediastino e hiliar derecho. No se identifican lesiones óseas destructivas.
IMPRESIÓN: Signo enfermedad pulmonar intersticial fibrosa con patrón de posible UIP.